Tomografía computada de tórax

Hallazgos:
Vía aérea principal permeable. No se observa focos de condensación. Dos nódulos pulmonares de 5 mm en el segmento basal anteromedial del lóbulo inferior izquierdo (225), que puede corresponder a linfonodos intrapulmonares. No se observa nódulos de morfología sospechosa. No se observa derrame pleural ni pericárdico. Grandes vasos mediastínicos permeables y de calibre normal. Placas de ateroma calcificadas parietales aórticas. Corazón de tamaño normal. Secuela de infarto en la pared lateral del VI. Calcificaciones coronarias. No se observa derrame pericárdico. Tampoco se observaron adenopatías. Aumento difuso de tamaño leve de la glándula tiroides. Secuela de fractura del sexto arco costal anterior derecho y en arco costales anteriores izquierdos.

Impresión diagnóstica:
Ateromatosis aortocoronaria. Bocio leve.